Tomografía computada de tórax
Hallazgos: Tráquea y bronquios principales permeables. Múltiples nódulos en ambos campos pulmonares no visibles en examen previo, los mayores de 12 m en el segmento posterior del lóbulo superior derecho, de 8 mm en el segmento basal lateral del lóbulo inferior derecho, de 8 mm en el segmento basal medial del mismo lóbulo, de 7 mm en el segmento inferior de la língula y de 8 mm en el segmento basal antero medial del lóbulo inferior izquierdo. Banda atelectásica en base pulmonar derecha. No se observa derrame pleural. Aorta y grandes vasos mediastínicos permeables y de calibre conservado. No se observa linfonodos mediastínicos mayores de 10 mm de diámetro. Corazón de tamaño normal. No se observa derrame pericárdico.
Impresión: Múltiples nódulos bilaterales de reciente aparición, compatibles con metástasis.